Tomografía computada de tórax

Hallazgos:
En el territorio vascular pulmonar no se observan defectos de llene que sugieran tromboembolismo. El tronco de la arteria pulmonar es de calibre normal y la relación ventrículo derecho-ventrículo izquierdo es menor de 1. En el parénquima pulmonar destacan múltiples bronquiectasias y bronquioloectasias asociado a panalización, opacidades lineales irregulares y aumento de densidad en vidrio esmerilado compatible enfermedad intersticial con fibrosis. Estas alteraciones se distribuyen principalmente en el pulmón derecho comprometiendo a la región media y superior. En el ápice del pulmón derecho se observa una cavidad de 6.1 cm., de pared fina que no presenta una evidente comunicación las bronquiectasias visibles. En el pulmón izquierdo las bronquiectasias y panalización se ubican en el segmento apicoposterior del LSI, segmento anteromedial y posterior del lóbulo inferior. Enfisema pulmonar centrolobulillar. Ocupación del espacio aéreo subpleural en el lóbulo inferior derecho extendiéndose a la cisura Placa pleural calcificada en el hemitórax izquierdo. No se observa derrame pleural. Ateromatosis aórtica y de arterias coronarias. Linfonodos mediastínicos paratraqueales levemente aumentados de tamaño. Pequeña hernia hiatal por deslizamiento.

Impresión:
Examen sin hallazgos sugerentes de tromboembolismo pulmonar. Fibrosis pulmonar de distribución parcheada, mayor en el pulmón derecho sin características típicas de UIP. Cavidad residual en el segmento apical del lóbulo superior derecho. Enfisema pulmonar Ateromatosis aórtica y de arterias coronarias.